Tomografía computada de tórax

Descripción de hallazgos:
Se observan defectos de llene compatibles con trombos en ramas arteriales pulmonares para los segmentos anterior del LSD, lateral del LM, basal lateral del LID y basal posterior del lóbulo inferior izquierdo, asociado a opacidad pulmonar base pleural en el LID compatible con un infarto pulmonar. Aorta torácica de calibre y trayecto conservados en todos sus segmentos. Catéteres venosos yugulares con sus extremos en la vena cava superior. Tronco de la arteria pulmonar de 24 mm de diámetro. Corazón de tamaño normal, con relación VD/VI >1. Leve derrame pericárdico. Como variante anatómica la arteria carótida común izquierda se origina del tronco braquiocefálico derecho. La arteria vertebral izquierda se origina del arco aórtico. Linfonodos mediastínicos de tamaño normal. Derrame pleural laminar bilateral. Árbol traqueo-bronquial principal permeable. Tubo traqueal a 10mm de la carina, en posición baja. Atelectasias subsegmentarias, basales bilaterales. No se observan nódulos mayores a 4mm. Tiroides aumentada de tamaño, heterogénea.

Impresión diagnóstica:
Tromboembolismo pulmonar multisegmentario, asociado a infarto pulmonar en el LID y signos de sobrecarga ventricular derecha. Leve derrame pericárdico. Derrame pleural laminar bilateral. Tubo traqueal mal posicionado. Signos de tiroiditis. Se sugiere evaluar con ultrasonido.